Informe de TC de tórax

Descripción de hallazgos:
Tubo traqueal permeable, con su extremo distal a 27 mm de la carina, impresiona sobredistensión del cuff. Bronquios principales permeables. Atelectasia y condensación en ambos lóbulos inferiores que comprometen preferentemente las regiones posteriores. A derecha es más extenso que en el lado izquierdo. No se observan cambios inflamatorios de la vía aérea adyacente o signos evidentes de un compromiso infeccioso soberagregado en este examen sin uso de contraste. No se observan nódulos pulmonares mayores de 4 mm. Mínima cantidad de líquido pleural laminar. Corazón de tamaño normal. Pericardio normal. Aorta torácica y arteria pulmonar de calibre y trayecto conservado. Catéter venoso central subclavio derecho con su extremo distal en vena cava superior. No se observa linfonodos mediastínicos mayores de 10 mm. Sonda enteral avanzada hacia el estómago, presenta loop redundante dentro de la cámara gástrica. No se observa lesiones traumáticas ni destructivas evidentes en el esqueleto torácico.

Impresión:
Atelectasias parciales de ambos lóbulos inferiores. No hay signos sugerentes de un compromiso infeccioso sobreagregado. Sobre distensión del cuff del tubo traqueal.